Antecedentes:
NAC a repetición. No se cuenta con exámenes previos.

Descripción de hallazgos:
Vía aérea principal permeable. Engrosamiento bronquial difuso, con algunas dilataciones bronquiales en lóbulo medio y lóbulos inferiores. Disminución de volumen del campo pulmonar izquierdo, con ascenso del hemidiafragma ipsilateral. No se observa imágenes de condensación. Pequeñas opacidades nodulares centrolobulillares en los segmentos basales medial y posterior del lóbulo inferior derecho. Finas densidades lineales periféricas en los segmentos basales del lóbulo inferior derecho, que persisten en prono. Nódulo pulmonar sólido de 4 mm en el segmento superior del lóbulo inferior derecho (imagen 139). Pericardio sin alteraciones. No se observa derrame pleural. Grandes vasos mediastínicos de calibre y trayecto conservados. Finas calcificaciones aórticas. Corazón de tamaño normal. Calcificaciones coronarias. No se observan adenopatías mediastínicas. Esqueleto torácico sin lesiones de aspecto agresivo.

Impresión:
Pequeñas opacidades nodulares centrolobulillares en el lóbulo inferior derecho, de aspecto inflamatorio. Bronquiectasias bilaterales. Leves cambios fibróticos pulmonares basales derechos. Pequeño nódulo pulmonar derecho, de origen indeterminado. Ateromatosis aortocoronaria. Ascenso del hemidiafragma izquierdo, que puede estar dada por parálisis diafragmática.